TOMOGRAFÍA COMPUTADA DE TÓRAX
DESCRIPCIÓN DE HALLAZGOS: Árbol tráqueo bronquial principal permeable. No se observa foco de condensación. No se observa nódulos pulmonares mayores de 4 mm de diámetro. Opacidades en banda y en vidrio esmerilado en las bases pulmonares, con signos de disminución de volumen, sin cambios significativos respecto a estudio previo. Superficies pleurales y pericárdica sin alteraciones. Corazón de tamaño normal. Grandes vasos mediastínicos de calibre y trayecto conservado. No se observa linfonodos mediastínicos mayores de 10 mm de diámetro menor. Reservorio de quimioterapia en la pared torácica anterior izquierda, con su extremo distal en vena braquiocefálica izquierda. No se observa lesiones óseas traumáticas ni destructivas evidentes.
IMPRESIÓN DIAGNÓSTICA: Examen sin evidencias de diseminación en el tórax de enfermedad de base. Opacidades parenquimatosas basales de aspecto residual, sin cambios.